Hallazgos: Examen limitado por artefacto de movimiento respiratorio. Tráquea y grandes bronquios permeables, de calibre normal. Alteración difusa de parénquima pulmonar caracterizada por aumento irregular de la densidad en vidrio esmerilado, algunas opacidades reticulares, y áreas de atrapamiento aéreo en la adquisición en espiración, sin panal. Nódulo de 5 mm en la língula (se4 IM 51) áreas de fibrosis en relación a osteofitos vertebrales en lóbulo inferior derecho, y otro bandas de similares características en los segmentos basales de ambos lóbulos inferiores. Hernia hiatal por deslizamiento contiene fundus gástrico. Aorta torácica elongada, con calcificación severa del arco y leve en segmento descendente, arteria pulmonar dilatada a 39 mm. Silueta cardíaca levemente aumentada de tamaño. No hay derrames pleural, ni pericárdico. Acuñamiento vertebral por fractura osteoporótica no reciente, de la vértebra T12.
Impresión: Enfermedad pulmonar intersticial, de patrón no consistente con UIP, con características sugerentes de neumonía intersticial por hipersensibilidad. Atelectasias en banda en lóbulos inferiores. Signos de hipertensión pulmonar. Hernia hiatal. Fractura osteoporótica no reciente de vértebra dorsal baja. Nódulo pulmonar indeterminado.